HALLAZGOS: Tubo traqueal posicionado a 1 cm de la carina, bronquios principales permeables, el izquierdo con leve cantidad de contenido mucoso e impactación mucosa en bronquios segmentarios del lóbulo inferior. En comparación a estudio previo actualmente se ve permeable el bronquios del lóbulo inferior derecho. Los pulmones se ven poco insuflados, existiendo atelectasia parciales del lóbulo medio, y atelectasia pasiva casi completa de ambos lóbulos inferiores. Derrame pleural aumentado con respecto a control previo, de modo que a derecha presenta un espesor aproximado de 6 cm, y a izquierda 15 mm. Persiste masa mediastínica paratraqueal derecha y subcarinal de leve menor tamaño aparentemente que en estudio previo (que fue contrastado). Vía venosa central yugular izquierda, con extremo del catéter cercano a la vena cava superior. No observo derrame pericárdico. Disminución de la densidad del pool sanguíneo, compatible con anemia. Sonda enteral por esófago torácico, con extremo distal dirigido al abdomen. No observo lesiones óseas.
IMPRESIÓN DIAGNÓSTICA: Control masa mediastínica que muestra leve disminución de tamaño. Contenido mucoso ocupando parcialmente bronquio izquierdo y segmentarios del lóbulo inferior izquierdo. Derrame pleural en aumento, especialmente a derecha, que determina atelectasia en lóbulo inferior derecho.